TOMOGRAFÍA COMPUTADA DE TÓRAX
DESCRIPCIÓN DE HALLAZGOS: Vía aérea principal permeable. No se observa focos de condensación. Bandas atelectásicas bibasales. No se identifica nódulos pulmonares sospechosos. Superficie pleural lisa, sin derrame. Grandes vasos mediastínicos permeables. Leve dilatación de la aorta ascendente hasta 40 mm. Placas de ateroma calcificadas parietales aórticas y en troncos supraaórticos. Corazón levemente aumentado tamaño. No se observa derrame pericárdico. Calcificaciones coronarias. Linfonodos mediastínicos paratraqueales inferiores bilaterales de hasta 11 mm. Pequeñas adenopatías axilares izquierdas. Catéter yugular derecho con extremo distal en vena cava superior. No se observa lesiones óseas infiltrativas.
IMPRESIÓN: Pequeñas adenopatías mediastínicas y axilares izquierdas. Ateromatosis aortocoronaria. Leve dilatación de aorta ascendente.